TOMOGRAFÍA COMPUTADA DE TÓRAX
DESCRIPCIÓN DE HALLAZGOS: Aorta de morfología y calibre normal, sin engrosamientos parietales, salientes del perfil u otra imagen sugerente de disección. Corazón de tamaño y morfología conservada con normal relación de sus cavidades. No se observa derrame pericárdico. Linfonodos hiliares y mediastínicos de tamaño normal. Esófago de morfología conservada. No se observa enfisema mediastínico. Traqueocele derecho de 1,4 cm de diámetro. Tráquea y bronquios principales permeables. Opacidades lineales hipoventilatorias basales posteriores bilaterales. No se observan focos de condensación ni nódulos. Superficies pleurales normales.
IMPRESIÓN: Pequeño traqueocele. Opacidades hipoventilatorias basales bilaterales.